TC de tórax
Hallazgos: Bronquiectasias saculares en el lóbulo inferior izquierdo con atelectasia parcial de este lóbulo. Algunas de ellas tienen impactación mucosa y se asocian a ocupación del espacio aéreo en la periferia pulmonar. Calcificaciones parenquimatosas izquierdas. En el resto parénquima se observan también bronquiectasias, algunas saculares y otras varicosas, en menor magnitud, asociado a impactación de la vía aérea distal, particularmente en la base derecha. No se observan focos de condensación ni nódulos sospechosos. Signos de atrapamiento aéreo en el LID. Leves cambios fibrosos apicales bilaterales Engrosamiento pleural en placas de distribución parcheada bilateral, con una de las placas parcialmente calcificada ubicada en la superficie diafragmática derecha, lo que es sugerente de una enfermedad pleural relacionada al asbesto. No se observa derrame pleural. Grandes vasos del mediastino de trayecto y calibre conservado. Placas de calcio en la pared aórtica. Corazón de tamaño normal. No se observan linfonodos mediastínicos o hiliares aumentados de tamaño.
Impresión: Bronquiectasias bilaterales, más destacadas en el lóbulo inferior izquierdo con atelectasia parcial de este lóbulo, similar a lo descrito previamente. Los focos de relleno alveolar pueden estar en el contexto de un compromiso infeccioso agregado. Placas pleurales con aspecto de una enfermedad pleural relacionada al asbesto. Leves cambios fibrosos apicales bilaterales.